Hallazgos:
Tráquea y bronquios principales permeables. Engrosamiento de las paredes bronquiales, mayor en base izquierda. Tapones mucosos de bronquios distales en lóbulos inferiores. Grandes vasos mediastínicos de calibre conservado. Tronco de la arteria pulmonar mide 26 mm. Algunas placas ateromatosas calcificadas en la aorta. Condensación y atelectasia de la língula. Otros pequeños focos de relleno alveolar periféricos en el segmento basal anterior del lóbulo inferior derecho y peribroncovasculares en el lóbulo inferior izquierdo. Densidades nodulares centrolobulillares en vidrio esmerilado en língula y segmento apicoposterior de lóbulo superior izquierdo. Opacidades en vidrio esmerilado mal definidas en relación a cambios degenerativos en la columna dorsal No se observa derrame pleural. No se identifica adenopatías mediastínicas ni hiliares. Corazón aumentado de tamaño por aumentado de tamaño del VI. Marcapaso bicameral en el tercio medio del hemitórax izquierdo con extremos distales de electrodos en orejuela derecha y en tercio apical ventrículo derecho. Esqueleto óseo sin lesiones de aspecto infiltrativo. Cambios degenerativos multisegmentarios. Hipercifosis dorsal. Muy pequeña hernia hiatal por deslizamiento.

Impresión diagnóstica:
Focos de condensación bilaterales, con mayor compromiso de la língula y pequeños nódulos centrolobulillares en el lóbulo superior izquierdo, de aspecto inflamatorio - Infeccioso. Ateromatosis cálcica aórtica.